TC de tórax

Descripción de hallazgos:
Árbol tráqueo-bronquial principal permeable Leve disminución del calibre de los bronquios para los segmentos inferiores derechos en su segmento proximal, secundario a compresión extrínseca por adenopatías. No se observa imágenes de condensación. Múltiples nódulos pulmonares sólidos, de distribución al azar y de comportamiento hipervascular con centro hipodenso, el de mayor tamaño se ubica en el segmento superior del lóbulo inferior izquierdo y mide 15 x 13,5 mm (imagen 115). El segundo nódulo de mayor tamaño se ubica en el segmento posterior del lóbulo superior derecho y mide 10 x 9,5 mm. (imagen 198) No se observa derrame pleural. Corazón de tamaño normal. Pericardio sin alteraciones. Calcificaciones en arterias coronarias. Grandes vasos mediastínicos de trayecto y calibre conservado. Con calcificaciones parietales aórticas y el origen de los troncos supraaórticos. Adenopatías hiliares bilaterales, también de comportamiento hipervascular y centro hipodenso, la de mayor tamaño a derecha, mide 28 x 28. Se observan también una adenopatía subcarinal de 11 mm. No se observa lesiones destructivas en esqueleto torácico. Cage intersomático y material de osteosíntesis en columna cervical inferior.

Impresión:
Nódulos pulmonares bilaterales y adenopatías hiliares y mediastínicas, compatibles con localizaciones secundarias. Ateromatosis cálcica aortocoronaria.